Tomografía computada de tórax
Descripción de hallazgos: Tráquea y bronquios principales permeables, de calibre normal. Engrosamiento de tejido peribronquial en torno a los hilios, asociado a adenopatías mediastínicas pretraqueales con calcificaciones en su interior, elementos sugerentes de enfermedad granulomatosa antigua, tal como sarcoidosis o neumocioniosis. Parénquima pulmonar sin focos de condensación. Se observan múltiples nódulos pulmonares menores de 4 mm inespecíficos y 2 nódulos sólidos que miden 8 mm y 7 mm ubicados en el segmento lateral del lóbulo inferior derecho y en el segmento lateral del lóbulo inferior izquierdo. En el parénquima pulmonar se observa un patrón micronodular y enfisema centroacinar con predominio en los lóbulos superiores. Grandes vasos de trayecto normal. La aorta ascendente mide 40 mm y la descendente 29 mm, presenta placas de ateroma en su pared. El tronco de la arteria pulmonar mide 29 mm. Corazón de tamaño normal. Pericardio sin alteraciones. Lesiones blásticas vertebrales en vértebras L2, L3 y L5.
Impresión: 2 nódulos pulmonares de aspecto sólidos, y lesiones blásticas vertebrales que pueden corresponder a implantes. Patron micronodular pulmonar , asociado a leve enfisema y adenopatias mediastinicas calcificadas, sugerentes de enfermedad granulomatosa, considerar neumoconiosis y sarcoidosis entre diagnosticos diferenciales.